TC de tórax

Hallazgos:
Se logra adecuada opacificación de la arteria pulmonar de sus ramas principales. No se identifican defectos de llene categóricos en el árbol arterial pulmonar sugerentes de tromboembolismo. Corazón aumentado de tamaño en forma global, con marcada dilatación ventricular izquierda. Leve derrame pericárdico. Tronco de la arteria pulmonar aumentada de calibre, mide 32 mm. Vía aérea central principal permeable. Moderado a severo derrame pleural derecho y laminar izquierdo. Se asocia imagen de condensación lobar inferior izquierda, con algunas áreas de realce heterogéneo y otras imágenes de opacidad en vidrio esmerilado. Otro foco de condensación en el segmento medial del lóbulo medio. Opacidades en vidrio esmerilado adyacentes al derrame y engrosamiento liso de los septos, de aspecto congestivo. Numerosos nódulos pulmonares sólidos bilaterales de distribución aleatoria, redondeados, bien definidos y de distintos tamaños, con los mayores que miden entre 13 y 15 mm en ambos lóbulos superiores. Calcificaciones en vasos coronarios y en aorta. Adenopatías mediastínicas paratraqueales superiores e inferiores derechas e hiliares izquierdas de hasta 11 mm. Esqueleto torácico sin lesiones agresivas evidentes.

Impresión:
Estudio negativo para tromboembolismo pulmonar. Focos de condensación en lóbulo inferior derecho y lóbulo medio que impresionan de origen inflamatorio infeccioso. Se sugiere controlar su evolución para descartar otra etiología. Nódulos pulmonares bilaterales que dado sus características pueden corresponder a implantes secundarios. Parece menos probable un origen inflamatorio infeccioso. Moderado a severo derrame pleural derecho y leve derrame pleural izquierdo y pericárdico. Cardiomegalia global, con severa dilatación ventricular izquierda Dilatación del tronco de la arteria pulmonar, que puede reflejar hipertensión pulmonar. Signos de congestión pulmonar.